Tomografía computada de tórax

Hallazgos:
Árbol traqueo-bronquial principal permeable. Cambios postquirúrgicos de lobectomía del LID, con leve engrosamiento de la pleura basal. Pequeños focos de vidrio esmerilado asociado a árbol en brote en el segmento lateral del lóbulo medio, pequeños focos de relleno alveolar asociados a vidrio esmerilado y árbol en brote en el segmento anterior del LSD no evidentes en estudio previo, probablemente de naturaleza inflamatorio - Infecciosa. Nódulo en vidrio esmerilado de 3 mm en el segmento basal posterior del LII (imagen 184), sin cambios. Corazón de tamaño normal. Pericardio sin alteraciones. Grandes vasos mediastínicos de trayecto y calibre normales. Linfonodos mediastínicos sin cambios respecto a estudio previo. Esqueleto torácico sin lesiones traumáticas ni infiltrativas evidentes.

Impresión:
Pequeños focos de relleno alveolar y bronquiolitis en el campo pulmonar derecho. Nódulo subsólido del LII, sin cambios. Cambios postquirúrgicos de lobectomía inferior derecha.